TOMOGRAFÍA COMPUTADA DE TÓRAX

HALLAZGOS:
Tráquea y bronquios permeables, de calibre normal. Enfisema pulmonar centrolobulillar y paraseptal en ambos lóbulos superiores y segmentos basales del lóbulo inferior izquierdo, sin variación significativa en comparación a examen previo. Opacidades lineales de aspecto cicatricial en el lóbulo superior derecho, sin cambios. No han aparecido nódulos pulmonares ni focos de condensación. Pequeño granuloma calcificado en el segmento superior del lóbulo inferior derecho. No se observa derrame pleural. Grandes vasos de trayecto y calibre conservado. Placa de ateroma calcificada en la pared aórtica y en arterias coronarias. Corazón de tamaño normal. Pericardio sin alteraciones. No se observa linfonodos hiliares o mediastinicos aumentados de tamaño. Catéter subclavio izquierdo con extremo distal a nivel de la vena cava superior. Gastrectomía total

IMPRESIÓN:
Examen sin hallazgos sugerentes de diseminación secundaria intratorácica. Enfisema pulmonar.